Informe de TC de tórax

Descripción de hallazgos:
Vía venosa derecha con extremo distal en vena cava superior. Corazón y vasos mediastino sin alteraciones significativas en este estudio. No observo adenopatías en mediastino. Derrame pleural bilateral de escasa cuantía, atelectasia pasiva de segmentos basales de lóbulos inferiores. Se demostró nódulos o masas pulmonares. Persiste alteración difusa del esqueleto con lesiones líticas y escleróticas, sin variación significativa. Resto sin cambios.